Informe de TC de tórax

Descripción de hallazgos:
La imagen de trombo adosada a la pared inferior del arco aórtico que se controla ha disminuido significativamente de tamaño, de modo que actualmente se ve representada por una pequeña imagen lineal, de unos 5 mm. Aorta ascendente y descendente de calibre normal. No observo hematoma mural ni disección. Hay algunas placas ateromatosas blandas en la aorta descendente distal, y el tronco arterial braquio cefálico. Corazón de tamaño normal. El trayecto proximal del tronco celiaco y la mesentérica superior y ambas arterias renales se ve permeable. El parenquimograma del hígado y el bazo es homogéneo y existe un mayor grado de perfusión periférica en las áreas infartadas del riñón izquierdo, permaneciendo el defecto en la región central. La tráquea y los bronquios principales permeables. Opacidades en árbol en brote en el lóbulo inferior derecho sugerentes de bronquiolitis.

Impresión diagnóstica:
Disminución significativa de tamaño de la lesión del arco aórtico que se controla. Resto del estudio sin variación significativa.